Tomografía computada de tórax
Descripción de hallazgos: Árbol traqueo bronquial permeable. Enfisema paraseptal y centrolobulillar bilateral. Opacidades lineales periféricas con engrosamiento septal intralobulillar y bronquiolectasias por tracción, bilaterales, periféricas y con gradiente ápico-basal, compromiso que permanece de similar extensión que en examen previo. No se observa panalización. No se observa nódulos pulmonares sospechosos. Grandes vasos mediastínicos de calibre y trayecto normal. Calcificaciones parietales aórticas. No se observa derrame pleural. Adenopatías mediastínicas paratraqueales inferiores bilaterales de hasta 12 mm, sin cambios. Corazón de tamaño normal. Calcificaciones en arterias coronarias. Esqueleto torácico sin lesiones traumáticas ni infiltrativas evidentes. Nódulo hipodenso tiroideo derecho de 10 mm.
Impresión diagnóstica: Enfisema pulmonar asociado a fibrosis, estable. Adenopatías mediastínicas, sin cambios. Ateromatosis aortocoronaria. Nódulo tiroideo.